Informe de TC de tórax
Antecedentes: Nódulo en cisura izquierda. Se compara con examen de 12/03/2016.
Descripción de hallazgos: Árbol traqueo-bronquial principal permeable. No se observa focos de condensación. Leve a moderado enfisema pulmonar de predominio paraseptal, con algunas opacidades en vidrio esmerilado adyacentes a los focos de enfisema, sin cambios. Nódulos pulmonares bilaterales, el mayor alargado paracisural izquierdo de 11 mm (imagen 192), puede corresponder a un linfonodo intrapulmonar, sin cambios. No han aparecido nuevos nódulos. Superficies pleurales y pericardio sin alteraciones. Grandes vasos mediastínicos permeables y de calibre conservado. Corazón de tamaño normal. No se observa adenopatías mediastínicas ni axilares. Imagen hipodensa hepática en el segmento VII de 27 mm, posiblemente quiste. Esqueleto torácico sin lesiones traumáticas ni destructivas.
Impresión diagnóstica: Nódulos pulmonares bilaterales de naturaleza indeterminada, sin cambios respecto a estudio previo. Enfisema pulmonar.